Hallazgos: Defectos de llene en el territorio vascular pulmonar que comprometen el tronco anterior, arteria interlobar, arterias para los segmentos basales del lóbulo inferior derecho, segmento anterior del lóbulo inferior izquierdo y língula y arteria para el lobulo inferior izquierdo de los segmentos basales, comptible con tromboembolismo. El tronco de la arteria pulmonar principal mide 25 mm. La relación ventrículo derecho-ventrículo izquierdo es mayor de 1. Linfonodos mediastínicos de tamaño normal. Placas calcificadas en aorta y arterias coronarias. Enfisema centrolobulillar de predominio en la mitad superior de ambos pulmones. No se observan focos de condensación. Superficies pleurales normales.
Impresión: Tromboembolismo pulmonar con signos de sobrecarga ventricular derecha. Enfisema pulmonar. Ateromatosis aórtica y de arterias coronarias.